Tomografía computada de tórax
Hallazgos: Tráquea y bronquios principales permeables, de calibre conservado. Enfisema paraseptal y centrolobulillar en ambos lóbulos superiores, con áreas de engrosamiento septal. No se observan imágenes de condensación ni nódulos mayores de 3 mm. Vasos mediastínicos de calibre normal. La arteria pulmonar mide 27 mm, la aorta ascendente 28 mm y la descendente 22 mm. No se observa linfonodos mediastínicos, hiliares ni parietales aumentados de tamaño. Corazón de tamaño normal. Pleura y pericardio sin alteraciones. Estructura ósea sin hallazgos significativos.
Impresión diagnóstica: Enfisema pulmonar. Estudio sin variaciones respecto a examen previo.